Informe de TC de tórax
Hallazgos: Árbol tráqueo-bronquial principal permeable. Grandes vasos mediastínicos de trayecto tortuoso. La aorta ascendente mide 39 mm. Pulmones hipoinsuflados, con vidrio esmerilado bibasal posterior, sin imágenes de condensación. Se observan al menos cuatro nódulos pulmonares sólidos bilaterales, el mayor de ellos mide 7 mm en el segmento posterior del lóbulo superior derecho y se encuentra parcialmente calcificado. No se observa derrame pleural. No se observa linfonodos mediastínicos aumentados de tamaño. Corazón de tamaño normal. Placas de ateroma calcificado de vasos supraaórticos y aortico-coronarios. Incurvación escoliótica de columna dorsal inferior hacia izquierda y cambios degenerativos multisegmentarios. Clips quirúrgicos en lecho vesicular.
Impresión diagnóstica: Nódulos pulmonares bilaterales, indeterminados. Ateromatosis cálcica de vasos supraaórticos y aóticos-coronarios.